TC de tórax
Descripción de hallazgos: Tráquea y bronquios principales permeables. Dos nódulos de 3 y 4 mm en el segmento apical del lóbulo superior derecho. Dos nódulos de 3 y 4 mm en el lóbulo medio. Nódulo de 3 mm en el segmento apical del lóbulo superior izquierdo. Dos nódulos a nivel de la língula, uno de ellos paracisural. Nódulo mal delimitado de aproximadamente 3 mm en el segmento basal posterior del lóbulo inferior izquierdo. Todos estos nódulos no son calcificados y no han variado respecto a estudio previo, tampoco se observa nuevos nódulos no calcificados. Dos granulomas calcificados de 3 mm en segmentos basales del lóbulo inferior izquierdo, sin variación. No hay derrame pleural. No observo signos de compromiso pulmonar intersticial. A nivel del mediastino no se observa adenopatías. Grandes vasos de calibre normal. Corazón de tamaño normal. No observo alteraciones pericárdicas.
Impresión: Control de nódulos pulmonares, estables respecto de control previo.